TC de tórax

Descripción de hallazgos:
Examen técnicamente adecuado, con buena opacificación de la arteria pulmonar y sus ramas. No se observan defectos de llene en el árbol arterial pulmonar compatibles con trombos. Tronco de la arteria pulmonar de calibre normal, mide 25 mm de diámetro. Dilatación fusiforme de la arteria pulmonar derecha, mide 29 mm. Cámaras cardiacas de tamaño conservado, con relación VD/VI < 1. Como variante anatómica se identifica origen común del tronco braquiocefálico derecho y arteria carótida común izquierda, compatible con arco bovino. Restantes grandes vasos mediastínicos sin alteraciones. Hipoplasia de arteria vertebral izquierda. Adenopatías axilares bilaterales y linfonodos sospechosos retropectoral derecho y supraclavicular a izquierda. A nivel intratorácico se observan adenopatías en cadena mamaria interna izquierda, paraaórticas, ventana aortopulmonar, paratraqueales derechas bajas y paracardiacas. Linfonodo de aspecto sospechoso adyacente al nacimiento de la Aorta de 7 x 9 mm. Adenopatias retrocurales a izquierda, donde configuran una masa adenopática de hasta 60 x 20 mm, la cual se insinúa hacia el neuroforamen de T11 a izquierda. Moderado derrame pleural izquierdo, con atelectasia pasiva casi completa del lóbulo inferior ipsilateral y leve engrosamiento congestivo de la cisura mayor del mismo lado. Pericardio sin alteraciones. Árbol traqueo-bronquial principal permeable. Nódulo de 3 mm calcificado, en segmento anterior del LSD. Probables áreas de atrapamiento aéreo en LID y LSI, en este estudio sin fase espiratoria. Fibrosis periosteofítica en segmento posterior del LID, sin valor patológico. Banda densa en língula. Imagen hipodensa en vertebra T10, con engrosamiento del trabeculado óseo en su interior, compatible con hemangioma. Imagen hipodensa con bordes escleroticos en T12, de aspecto no agresivo, que puede corresponder a un nódulo de Schmorl. Imagen hipodensa de 15 mm en el lóbulo tiroideo izquierdo.

Impresión:
Examen sin evidencias de tromboembolismo pulmonar. Adenopatias mediastínicas, retrocrurales, cervicales y axilares bilaterales, que plantean el diagnóstico diferencial de síndrome linfoproliferativo. Moderado derrame pleural izquierdo. Dilatación fusiforme de la arteria pulmonar derecha que puede reflejar algún grado de hipertensión pulmonar. Nódulo tiroideo izquierdo, que se debe estudiar dirigidamente con ecografía Hemangioma vertebral de T10.